Tomografía computada de tórax
Descripción de hallazgos: Examen técnicamente adecuado con buena opacificación de la arteria pulmonar y sus ramas. No se observa defectos de llene compatible con trombos. Tronco de la arteria pulmonar mide 28 mm de diámetro. Aumento de tamaño de la aurícula izquierda, relación VD/VI menor a 1. Calcificaciones en planos valvulares aórtico y mitral. Ateromatosis calcificada aortocoronaria, con dilatación de las arterias coronarias, especialmente la derecha. Linfonodos paratraqueales derechos superiores e inferiores, cervicales inferiores derechos y supraclaviculares, todos menores de 10 mm. Linfonodo hiliar derecho de 8 mm. No se observa derrame pleural ni pericárdico. Árbol tráqueo bronquial principal permeable. Pulmones sin imágenes de condensación ni nódulos. Tenues opacidades en vidrio esmerilado bibasales, en probable contexto de hipoinsuflación y movimiento respiratorio. Esqueleto torácico sin alteraciones. Marcapasos torácico izquierdo con electrodos con extremos en VD.
Impresión diagnóstica: Sin evidencias de tromboembolismo pulmonar. Ateromatosis cálcica aortocoronaria, con dilatación coronaria. Adenopatía hiliar derecha, inespecífica. Dilatación de la aurícula izquierda.